Informe de TC de tórax
Hallazgos: En el parénquima pulmonar se observa un patrón en mosaico de distribución difusa, de similares características a lo observado en estudio anterior. No se observan dilataciones bronquiales, signos de una enfermedad pulmonar intersticial ni focos de condensación. En las áreas de menor densidad las estructuras vasculares son algo menos destacadas. En el lóbulo superior derecho se observa un pequeño nódulo menor de 3 mm y en el lóbulo inferior derecho otro nódulo de 3 mm, sin cambios al comparar con estudio anterior. Superficies pleurales normales. En el mediastino destaca aumento de calibre de la arteria pulmonar con un diámetro de 3.5 cm. a nivel de la bifurcación. Ateromatosis aórtica y de arterias coronarias. Corazón aumentado de tamaño a expensas principalmente de las cavidades derechas. Linfonodos hiliares y mediastínico de tamaño normal.
Impresión: Patrón de atenuación en mosaico del parénquima asociado a signos de hipertensión pulmonar, lo que plantea la posibilidad de un TEP crónico. Ateromatosis aórtica y de arterias coronarias. Nódulos pulmonares sin cambios al comparar con estudio anterior.